TC de tórax

Hallazgos:
Árbol traqueo-bronquial principal permeable. Leve engrosamiento bronquial. No se identifica imágenes de condensación. La lesión quística subpleural del segmento apical del lóbulo superior derecho que se controla, así como la del segmento apicoposterior del lóbulo superior izquierdo, no presentan cambios significativos. En particular la lesión apical derecha no ha variado significativamente de tamaño ni tampoco ha agregado engrosamientos parietales ni nodulares adyacentes. Mide 33 x 18 mm aproximadamente. Los pequeños nódulos pulmonares sólidos de 4 mm de los segmento basal lateral y basal medial del lóbulo inferior derecho (imágenes 174 y 206 respectivamente), no presentan cambios. Escaso retículo subpleural en el aspecto posterior del segmento superior del lóbulo inferior derecho, inespecífico. Superficies pleurales y pericardio sin alteraciones. Corazón de tamaño normal. Grandes vasos mediastínicos permeables y de calibre conservado. Placas ateromatosas hipodensas parcialmente calcificadas aórticas y en vasos supraaórticos, con algunas de superficie irregular en la aorta descendente. Como variante anatómica la carótida común izquierda se origina del tronco arterioso braquiocefálico. Linfonodos mediastínicos menores de 10 mm. Algunos linfonodos prevasculares y paraaórticos de hasta 5 mm. Esqueleto torácico sin lesiones óseas traumáticas ni destructivas. Espondilosis dorsal multisegmentaria.

Impresión:
Lesión quística apical derecha, inespecífica, sin cambios. Nódulos pulmonares derechos, estables. Ateromatosis aórtica y de vasos supraaórticos.